TC de tórax
Hallazgos: Vía aérea principal permeable con alguna calcificación parietales. Los pequeños nódulos en control no presentan variaciones en tamaño o número respecto a estudios previos. No han aparecido otros nódulos. No se identifican focos de condensación. No se observa derrame pleural ni neumotórax. Corazón de tamaño normal. No se identifica derrame pericárdico. Grandes vasos mediastínicos de trayecto normal. Tronco arteria pulmonar de 30 mm. Ateromatosis cálcica de la aorta de similar cuantía. Adenopatías paracardíacas derechas pequeñas y subaórtica de 10 mm, sin cambios. No han aparecido lesiones óseas traumáticas ni destructivas. Tornillos en cabeza humeral derecha Tiroides aumentada de tamaño, con nódulos bilaterales, sin cambios. Calcificación mamaria derecha, sin variaciones.
Impresión: Pequeños nódulos pulmonares sin variaciones. Ganglios mediastínicos levemente aumentados de tamaño sin cambios.